Tomografía computada de tórax

Hallazgos:
Tráquea y bronquios permeables, de calibre conservado. Pulmones presentan imágenes reticulares subpleurales asociadas a engrosamiento pleural bilateral de predominio en regiones medias y superiores, con bronquiolectasias apicales, sin variación respecto a controles previos. No se observan nódulos sospechosos. Superficies pleurales sin alteraciones. No se observan linfonodos hiliares o mediastínicos aumentados de tamaño. Grandes vasos del mediastino de trayecto y calibre conservado. El tronco de la arteria pulmonar mide 23 mm. Corazón de tamaño normal. Lesión esclerótica del cuerpo vertebral de T2, sin cambios. Reservorio de quimioterapia en región pectoral derecho con catéter en vena cava superior.

Impresión:
Examen sin signos de diseminación secundaria torácica. Hallazgos sugerentes de fibroelastosis pleuropulmonar, sin cambios respecto a exámenes previos.